INFORME DE TC DE TÓRAX

DESCRIPCIÓN DE HALLAZGOS:
Vía aérea central permeable. Nódulos de 4 mm en el segmento anterior del lóbulo superior derecho (imagen 90), de 6 mm en el segmento medial del lóbulo medio (imagen 173), de 4 y 3 mm en el segmento inferior de la língula (imagen 266) . Atelectasia parcial de aspecto cicatricial en el segmento anterior del lóbulo superior derecho. No se observan imágenes de condensación. Superficie pleural y pericardio sin alteraciones. Corazón de tamaño normal. Grandes vasos mediastínicos de calibre y trayecto normales, permeables. Ateromatosis cálcica aórtica. No se observan linfonodos mediastínicos aumentados de tamaño. Exostosis de 7 mm en el arco anterior del séptimo arco costal izquierdo, inespecífico. HALLAZGOS: Nódulos pulmonares bilaterales de naturaleza indeterminada. Ateromatosis aórtica.